Informe de TC de tórax
Hallazgos: Árbol tráqueo-bronquial principal permeable. Grandes vasos mediastínicos de trayecto y calibre normal. Pulmones bien insuflados, sin sombras de condensación. No se evidencian bronquiectasias. Tres nódulos de 4 mm en la periferia del segmento lateral del lóbulo medio Nódulo de 3mm en el segmento anterior del lóbulo superior izquierdo No se observa derrame pleural. No se observa linfonodos mediastínicos aumentados de tamaño. Corazón de tamaño normal. Nodulo de 17 mm en la glandula SSRR izquierda, compatible con adenoma (densidad de 0 UH).
Impresión diagnóstica: Pequeños nódulos pulmonares de aspecto indeterminado.